Tomografía computada de tórax

Hallazgos:
Árbol tráqueo-bronquial principal permeable. Existen dilataciones varicosas de los bronquios segmentarios y algunos subsegmentarios de manera bilateral, más evidentes hacia los segmentos mediales inferiores, con algunos tapones mucosos periféricos. No se identifican focos de condensación ni nódulos sospechosos. Tampoco hay evidencia de engrosamiento ni derrame pleural. Grandes vasos mediastínicos de trayecto y calibre normal. No se observa linfonodos mediastínicos aumentados de tamaño. Corazón de tamaño normal. El estudio en ventana ósea demuestra un asgo de fractura lineal que compromete el cuerpo de la escápula izquierda, sin desplazamiento significativo.

Impresión:
Bronquiectasias y bronquioloectasias bibasales cuyo origen probablemente no es post traumático actual. Idealmente correlacionar con antecedentes y/o imágenes previas. Fractura lineal del cuerpo de la escápula izquierda. Resto de estudio sin hallazgos de significado patológico.